TOMOGRAFÍA COMPUTADA DE TÓRAX

HALLAZGOS:
Tráquea y bronquios principales permeables. Parénquima pulmonar de volumen, y arquitectura conservados. Tenues opacidades centrolobulillares de predominio en lóbulos superiores compatible con bronquiolitis respiratoria, sin cambios significativos. Nódulo de 4 mm del lóbulo inferior derecho (imagen 125), sin variación. Cambios degenerativos disco vertebrales dorsales. Calcificación moderada del arco aórtico, leve arterias coronarias. Corazón de tamaño normal. Cambios postquirúrgicos de mastectomía izquierda. En la imagen de abdomen superior destaca disminución difusa de la densidad del hígado.

IMPRESIÓN DIAGNÓSTICA:
Pequeño nódulo pulmonar indeterminado, estable en tamaño. Signos de bronquiolitis respiratoria. Esteatosis hepática.